Hallazgos: Árbol tráqueo-bronquial principal permeable. No se observa imágenes de condensación. Pequeño nódulo de 2 mm en el segmento superior del lóbulo inferior izquierdo, sin cambios (imagen 234). No se observa aparición de nuevos nódulos. Leve enfisema centrolobulillar. Pleura sin alteraciones. Corazón de tamaño normal. Pericardio sin alteraciones. Grandes vasos mediastínicos de trayecto y calibre normal. Ateromatosis de arco y aorta descendente. Reservorio de quimioterapia en pared torácica derecha con catéter hasta vena cava superior. Adenopatía hiliar izquierda de menor tamaño, mide 19 por 10 mm, versus 19 por 13 mm en estudio previo. No se observa lesiones infiltrativas del esqueleto óseo.
Impresión diagnóstica: Adenopatía del hilio pulmonar izquierdo, de leve menor tamaño. Pequeño nódulo pulmonar en LII, sin cambios.